Informe de TC de tórax

Hallazgos:
Se logra adecuado contraste a nivel de arteria pulmonar y ramas segmentarias. Se observa defectos de llene centrales en el tronco anterior de la arteria para el lóbulo superior derecho, de rama segmentaria del lóbulo medio, rama interlobar y basales del LID. Tambien se aprecian defectos de llene segmentarios del lóbulo superior izquierdo. Arteria pulmonar a nivel de la bifurcación de calibre normal. Cámaras cardiacas de tamaño normal, sin desviación de septo y con relación VD/VI menor a 1. Árbol tráqueo-bronquial principal permeable. Grandes vasos mediastínicos de trayecto y calibre normal. Pulmones bien insuflados, sin imágenes de condensación ni nódulos. No se observa derrame pleural. No se observa linfonodos mediastínicos aumentados de tamaño.

Impresión:
Tromboembolismo pulmonar agudo bilateral sin signos de sobrecarga ventricular.